TC de tórax
Hallazgos: Examen técnicamente aceptable, con regular opacificación de la arteria pulmonar y sus ramas. No se observan defectos de llene en el árbol arterial pulmonar compatibles con trombos. Tronco de la arteria pulmonar de 29 mm de diámetro. Cámaras cardiacas de tamaño conservado, con relación VD/VI < 1. Se ha resuelto el derrame pleural bilateral. Disminución del derrame pericárdico. Árbol traqueo-bronquial principal permeable. Resolución casi completa del compromiso alveolar bilateral, persistiendo algunas opacidades nodulares en vidrio esmerilado y engrosamiento septal, con algunos pequeños focos de condensación en segmentos posterior del lóbulo superior y en el segmento superior del lóbulo inferior derechos, así como en el segmento anterior del lóbulo superior izquierdo, algunos con distribución peribroncivascular. Resto del estudio sin cambios.
Impresión diagnóstica: Examen sin evidencia de tromboembolismo pulmonar. Regresión casi completa del extenso compromiso aveolar, persistiendo focos de condensación pequeños y opacidades en vidrio esmerilado, que pueden estar en contexto de remanenes de hemorragias o compromiso inflamatorio dentro de otras opciones. Disminución del derrame pericárdico.